Antecedentes:
Obs TBC.

Descripción de hallazgos:
Tráquea y bronquios permeables. Engrosamiento bronquial, mayor en el pulmón derecho. Numerosos nódulos pulmonares centrolobulillares, la mayoría de ellos con morfología de árbol en brote que se distribuyen principalmente en el lóbulo inferior derecho y el lóbulo medio. Se asocian a un foco de aumento atenuación en vidrio esmerilado periférico en el lóbulo inferior. No se observan lesiones cavitadas. Superficies pleurales normales, sin derrame. No se observan nódulos sospechosos. Aorta torácica y arteria pulmonar de calibre normal. Corazón de tamaño normal. Linfonodos hiliares y mediastínicos de tamaño normal. Glándula tiroides estructura heterogénea. No se identifican adenopatías supraclaviculares. No se identifican lesiones óseas.

Impresión:
Hallazgos tomográficos compatibles con una bronquiolitis infecciosa. Se sugiere controlar.